Tomografía computada de tórax

Hallazgos:
Árbol tráqueo-bronquial principal permeable. Diámetro del aneurisma de la aorta ascendente sin cambios respecto a examen previos, mide 5 cm aproximadamente. La raíz aórtica mide 3 cm. a nivel del anillo, 4, 2 cm. a nivel sinusal y 3,6 cm en la unión sino tubular. Pulmones bien insuflados, sin sombras de condensación ni nódulos. No se observa derrame pleural. No se observa linfonodos mediastínicos aumentados de tamaño. Corazón de tamaño normal.

Impresión diagnóstica:
Aneurisma de la aorta ascendente, sin cambios respecto a examen previo. Discreto aumento de los diámetros de la raíz aórtica.